TC DE TÓRAX
HALLAZGOS: Vía aérea principal permeable. Leve dilatación bronquial cilíndrica en la língula. No se observa focos de condensación. Atelectasia parcial del lóbulo inferior derecho y atelectasias en banda en el lóbulo inferior izquierdo y língula. Derrame pleural derecho leve y laminar izquierdo. Grandes vasos mediastínicos permeables y de calibre conservado. Corazón de tamaño normal. Leve cantidad de líquido pericárdico. No se observaron adenopatías. Sin lesiones óseas de carácter destructivo.
IMPRESIÓN: Leve derrame pleural derecho y laminar izquierdo. Atelectasias basales.